Informe de TC de tórax

Hallazgos:
Árbol traqueo-bronquial principal permeable. Tenue engrosamiento bronquial. No han aparecido imágenes de condensación ni nódulos sospechosos. Bandas atelectásicas basales derechas, sin cambios. Un pequeño nódulo calcificado en segmento superior del lóbulo inferior izquierdo, benigno. Superficies pleurales y pericardio sin alteraciones. Corazón de tamaño normal. Grandes vasos mediastínicos de trayecto y calibre normales. No se observan linfonodos mediastínicos aumentados de tamaño. Linfonodo epicardiofrénico derecho de 7 mm, sin cambios. Esqueleto torácico sin lesiones de aspecto agresivo.

Impresión diagnóstica:
Estudio sin hallazgos patológicos. Linfonodo epicardiofrénico derecho sin cambios.